TC de tórax

Antecedentes clínicos:
Artritis reumatoidea. Sospecha de linfoma.

Descripción de hallazgos:
Tráquea y bronquios permeables, de calibre conservado. No se observan focos de condensación ni nódulos sospechosos. Quiste del espacio aéreo bilaterales, el mayor de ellos de 23 mm en el lóbulo superior derecho. No se observa derrame pleural. Aorta torácica trayecto y calibre conservado. Tronco de arteria pulmonar de calibre normal. Corazón de tamaño normal. No se observan linfonodos hiliares o mediastínicos aumentados de tamaño. Adenopatías cervicales inferiores, infraclaviculares y axilares, de hasta 16 mm de en el eje menor. No se observan lesiones óseas. Nódulo tiroideo derecho de 12 mm.

Impresión:
Adenopatías cervicales inferiores, infraclaviculares y axilares bilaterales. Quistes del espacio aéreo bilaterales que puede ser secundario a su colagenopatía (LIP). Nódulo tiroideo derecho.